Hallazgos:
Contraste adecuado de la arteria pulmonar y sus ramas, no se observaron defectos de llenado que sugieran trombos. Tronco de la arteria pulmonar de calibre normal, mide 22 mm. Corazón de tamaño normal. Aorta torácica permeable y de calibre conservado. Pequeña placa de ateroma calcificada en el origen de la arteria subclavia izquierda y placas de ateroma no calcificadas en aorta descendente. Linfonodo paracardíaco derecho de 9 mm. Derrame pericárdico moderado, con densidad de agua, con un espesor máximo de 18 mm. Derrame pleural laminar bilateral. Vía aérea principal permeable. Divertículo traqueal posterolateral derecho. No se observa focos de condensación, imágenes en vidrio esmerilado ni nódulos pulmonares de carácter sospechoso. Atelectasias en banda en lóbulos inferiores. Sin lesiones óseas de carácter agresivo. Ginecomastia bilateral.

Impresión:
Sin evidencia de tromboembolismo pulmonar. Moderado derrame pericárdico. Derrame pleural laminar bilateral. Ateromatosis aórtica.